INFORME DE TC DE TÓRAX
DESCRIPCIÓN DE HALLAZGOS: En el territorio vascular pulmonar no se observan defectos de llene que sugieran tromboembolismo pulmonar. El tronco de la arteria pulmonar mide 2,8 cm. (normal). La relación ventrículo derecho - ventrículo izquierdo es normal, menor de 1. Tráquea y bronquios principales permeables y de calibre normal. No se observan focos de condensación ni nódulos pulmonares. No se observa derrame pleural. Corazón de tamaño normal. No se observan linfonodos hiliares o mediastínicos aumentados de tamaño.
IMPRESIÓN: Examen sin hallazgos sugerentes de tromboembolismo pulmonar.